TOMOGRAFÍA COMPUTADA DE TÓRAX
HALLAZGOS: Vía aérea central permeable. Parénquima pulmonar sin imágenes de condensación. Bandas atelectásicas basales izquierdas. Se observa un nódulo sólido ovalado de 7 x 19 mm en la periferia del segmento lingular. Grandes vasos mediastínicos de trayecto y calibre normal. Leve derrame pleural izquierdo. No se observa linfonodos mediastínicos aumentados de tamaño. Corazón de tamaño normal. No se observa derrame pericardico.
IMPRESIÓN: Nodulo pulmonar solido lingular de naturaleza indeterminada. Leve derrame pleural izquierdo.